TOMOGRAFÍA COMPUTADA DE TÓRAX
HALLAZGOS: Traquea permeable. Signos de lobectomía superior izquierda. Persisten los nódulos pulmonares sólidos y en vidrio esmerilado bilaterales distribución al azar, que muestran aumento de tamaño de aproximadamente 1 mm. No han aparecido nuevos nódulos. El de mayor tamaño se ubica en el segmento basal posterior del lóbulo inferior derecho, mide 11 mm. La masa de partes blandas de la pared torácica posterior y medial izquierda ha aumentado de tamaño, mide 88 mm en su diámetro mayor en el plano axial (medía 80 mm) y ha aumentado su extensión a la columna vertebral, especialmente comprometiendo el nivel T5 y su extensión al canal raquídeo actualmente es mayor del 50% de su diámetro, se asocia a osteólisis del cuarto y quinto arcos costales posteriores izquierdos. Cambios de aspecto postquirúrgico en arcos costales inferiores izquierdas. Derrame pleural laminar izquierdo. Doble arco aórtico. Significativa disminución de calibre de la vena yugular interna derecha, posiblemente por trombosis crónica. Corazón de tamaño normal. No se observa derrame pericárdico. Linfonodos mediastínicos de tamaño normal. Reservorio subcutáneo pectoral derecho con catéter con extremo distal en vena cava superior.
IMPRESIÓN DIAGNÓSTICA: Aumento de tamaño de la masa de la pared torácica izquierda. Discreto aumento de tamaño de los nódulos pulmonares bilaterales. Resto sin cambios significativos.